TOMOGRAFÍA COMPUTADA DE TÓRAX

HALLAZGOS:
Árbol traqueobronquial principal permeable. Compromiso pulmonar difuso caracterizado predominantemente por panal y retículo con bronquiolectasias por tracción de distribución cortical y basal. Escasos parches de atenuación en vidrio esmerilado en los lobulos inferiores. No se observan focos de condensación. Nódulo sólido de 7mm en segmento basal posterior derecho ( imagen 199). Nódulo poligonal de 7 mm paracisural en el LII (imagen 182). No se observa derrame pleural ni pericárdico. Corazón de tamaño normal. Grandes vasos mediastínicos de trayecto y calibre conservado. Arteria pulmonar dilatada, mide 34mm. Como variación anatómica se observa emergencia común de tronco braquiocefálico derecho y arteria carótida izquierda. Placas de ateroma calcificadas en arterias coronarias, aorta descendente y origen de arteria renal derecha. Implante metálico de revascularización miocárdica en el territorio de la arteria coronaria izquierda. No se observan adenopatías mediastínicas. Esqueleto torácico sin lesiones de aspecto destructivo.

IMPRESIÓN:
Enfermedad pulmonar fibrosante con patrón UIP (primaria o secundaria). Nódulo pulmonar indeterminado de 7mm en el lóbulo inferior derecho. Nódulo con características de linfonodo en el LII. Ateromatosis coronaria y aórtica.